Informe de TC de tórax
Hallazgos: Vía aérea principal permeable. Los quistes, las bronquiectasias y el vidrio esmerilado descrito en examen previo no presentan variaciones significativas. El área de mosaico en lóbulos superiores descrito, es menos evidente en estudio actual. Los nódulos calcificados bilaterales y los nódulos intraquísticos no calcificados, no presentan cambios. No han aparecido nuevos nódulos de características sospechosas. Persiste la ocupación parcial de un quiste con contenido mucoso en el segmento medial del LM. Superficie pleural sin alteraciones y pericardio sin alteraciones. Cambios postquirúrgicos de esófago-entero anastomosis. Corazón y grandes vasos mediastínicos sin alteraciones. Ateromatosis aórtica. Linfonodos mediastínicos de tamaño conservado. Fractura de la novena costilla derecha con signos de consolidación en evolución. Catéter con reservorio en el hemitórax superior izquierdo con extremo ubicado en vena cava superior.
Impresión diagnóstica: Estabilidad de la enfermedad pulmonar difusa con nódulos y quistes.